INFORME DE TC DE TÓRAX
HALLAZGOS: Control de nódulos pulmonares. Se cuenta con examen de febrero de 2019 para comparar. Hallazgos. Vía aérea principal permeable. No se observa focos de condensación. Varios nódulos pulmonares bilaterales en vidrio esmerilado, predominantemente en los lóbulos superiores, estables en número y tamaño. Pequeño nódulo sólido de 3 mm en el segmento basal lateral del lóbulo inferior derecho, sin cambios (201). No se observa derrame pleural. Grandes vasos mediastínicos de calibre normal. Calcificaciones parietales aórticas. Corazón de tamaño normal, no se observa derrame pericárdico. Hernia hiatal por deslizamiento. No se observaron adenopatías. Nódulo hipodenso tiroideo derecho posterior de 11 mm. Sin lesiones óseas de carácter destructivo. Leve disminución de altura anterior de cuerpo vertebral dorsal bajo.
IMPRESIÓN: Nódulos pulmonares en vidrio esmerilado múltiples, estables en número y tamaño. Hernia hiatal. Ateromatosis aórtica. Nódulo tiroideo derecho.